TC DE TÓRAX

DESCRIPCIÓN DE HALLAZGOS:
Tráquea y bronquios principales permeables. No se observan signos de fibrosis pulmonar. Atelectasias subsegmentarias bibasales. Corazón aumentado de tamaño. Grandes vasos mediastínicos de calibre y trayecto conservado. No se observa linfonodos mediastínicos aumentados de tamaño. Resto de linfonodos mediastínicos e hiliares de tamaño normal. Imagen renal izquierda que impresiona de aspecto quístico, de 39 mm de diámetro.

IMPRESIÓN DIAGNÓSTICA:
Sin evidencias de fibrosis pulmonar. Atelectasias bibasales. Leve cardiomegalia. Imagen renal izquierda de aspecto quístico.